Tomografía computada de tórax
Hallazgos: Árbol traqueo-bronquial principal permeable. Pulmones adecuadamente insuflados, no se observan focos de condensación. Nódulo pulmonar de 4,2 mm en segmento lateral del LM. Nódulo pulmonar de 3,6 mm en segmento basal lateral derecho. Nódulo de 3,3 mm ubicado a nivel de la língula y dos nódulos de 3 mm ubicados en segmento lateral del LII. Imágenes aisladas de enfisema pulmonar. Superficies pleurales y pericardio sin alteraciones. Corazón de tamaño normal. Grandes vasos mediastínicos de trayecto y calibre normales. No se observan linfonodos mediastínicos aumentados de tamaño. Se observan dos nódulos hipodensos de hasta 26 mm en lóbulo tiroídeo derecho. Incidentalmente se observa a nivel del cuerpo vertebral de T4 lesión osteolítica que ocupa gran parte del cuerpo vertebral, mide aproximadamente 35 x 24 mm, que se extiende hacia los elementos posteriores asociada a masa de partes blandas adyacentes y disminución significativa de amplitud del canal medular. Se observa una segunda lesión de similares características circunscrita a nivel del cuerpo vertebral de L1, que mide 21 x 23 mm, que no compromete el canal medular ni los elementos posteriores.
Impresión: Lesión osteolítica de aspecto agresivo a nivel del cuerpo vertebral de T4, con compromiso de los elementos posteriores, asociada a masa de partes blandas y raquistestenosis significativa a este nivel. Lesión osteolítica de aspecto agresivo del cuerpo vertebral de L1. Nódulos pulmonares de naturaleza indeterminada. Nódulos tiroídeos derechos que se sugiere estudiar dirigidamente con ultrasonido.